Informe de TC de tórax
Hallazgos: Válvula aórtica de morfología tricúspide. Aorta torácica de calibre normal en todos sus segmentos, con diámetro máximo en porción ascendente de 35 mm, donde muestra mínima ateromatosis mixta. Leve ateromatosis mixta en el arco y moderada en el segmento torácico descendente, con algunas placas de superficie levemente irregular. No se identifican flap de disección, hematomas intramurales ni estenosis significativas. Troncos supraaórticos de calibre conservado, con leve ateromatosis mixta. Como variante anatómica la carótida común izquierda nace del tronco arterioso braquiocefálico y la arteria vertebral izquierda nace del arco aórtico. Tronco de la arteria pulmonar de calibre normal. Corazón de tamaño normal. Extensas calcificaciones en vasos coronarios. Pericardio fino, sin derrame. Distancia mínima del borde posterior del esternón a la pared del VD de 16 mm. No se observa derrame pleural. Leve enfisema paraseptal y trazas de centroacinar, de predominio en lóbulos superiores. Vía aérea central principal permeable. Leve engrosamiento difuso bronquial. No se aprecien focos de condensación ni nódulos mayores de 5 mm. No se observan adenopatías en mediastino. Esqueleto torácico sin lesiones agresivas evidentes.
Impresión diagnóstica: Ateromatosis mixta de la aorta torácica y de troncos supraaórticos, con mínimas placas en segmento ascendente. Ateromatosis de vasos coronarios. Enfisema pulmonar leve.